TC de tórax

Hallazgos:
Tráquea y bronquios principales permeables. Grandes vasos mediastínicos de calibre conservado. No se observan focos de condensación. Opacidad algo nodular y en vidrio esmerilado en el segmento apical de superior derecho de 7 mm (imagen 59). No se identifican nódulos sólidos de aspecto sospechoso. Superficies pleurales y pericardio sin alteraciones. Corazón de tamaño conservado. Adenopatía hiliar izquierda de 12 mm. Adenopatías pericardio frénicas, con una de mayor tamaño la izquierda de 16 mm, que han aumentado de tamaño respecto a estudio previo disponible. También existen otras pequeñas adenopatías en cadena mamaria interna izquierda y retrocrurales derechas menores de 8 mm, que no muestran variación significativa. Esqueleto torácico sin lesiones de aspecto agresivo. Glándula tiroides aumentada de tamaño de forma difusa.

Impresión:
Opacidad nodular en vidrio esmerilado en lóbulo superior derecho, que puede ser de origen inflamatorio. Considerar controlar. Adenopatía hiliar derecha. Adenopatías pericardiofrénicas que han aumentado de tamaño y otras pequeñas retrocurles y en cadena mamaria interna derecha, sin cambios significativos. Bocio.